Hallazgos: Árbol traqueo-bronquial principal permeable. Pulmón derecho disminuido de volumen. Se observa un engrosamiento pleural nodular difuso. A nivel parenquimatosos pulmonar destaca engrosamiento del intersticio axial y de los septos interlobulillares de aspecto nodular, que predomina en los segmentos apicales y basales izquierdos, que impresiona en el contexto de una linfangitis carcinomatosa, además de múltiples opacidades nodulares de relleno alveolar mal definidas difusas en ambos campos pulmonares, que en el segmento posterior del LSI tienden a confluir. Se observa también un nódulo sólido de 27 mm en el segmento basal posterior del LII y una masa perihiliar derecha de aproximadamente 46 mm que engloba las estructuras bronquiales y vasculares hacia los lóbulos inferior y medio y que no mantiene un claro plano de clivaje con las estructuras mediastínicas. Leve derrame pericárdico. Corazón de tamaño normal. Grandes vasos mediastínicos de trayecto y calibre normales. Reservorio de quimioterapia en el plano subcutáneo infraclavicular derecho con catéter cuyo extremo distal se encuentra insinuado en la aurícula derecha. Adenopatías mediastínicas paratraqueales y subcarinales, hiliares bilaterales, cervicales inferiores izquierdas e infraclaviculares derechas. Esqueleto torácico sin lesiones traumáticas ni infiltrativas evidentes.
Impresión: Control de Ca cervicouterino con evidencias de diseminación intratorácica, con compromiso pleural, pulmonar y mediastínico según lo descrito. Adenopatías supraclaviculares.